TC de tórax

Antecedentes clínicos Tu esternal operado. Artritis reumatoide en tratamiento. Se dispone de tomografía computada previa del 29 junio de 2016 para comparar. Hallazgos. Aorta ascendente, cayado aórtico y descendente de calibres normales, con placas de ateroma parcialmente calcificadas algunas irregulares en las paredes. No se observan hematomas murales ni flap de disección. No se observan defectos de llene centrales en territorio arteria pulmonar evaluable sugerente de tromboembolismo. Moderado enfisema pulmonar centrolobulillar y paraseptal. Masa pulmonar de 4. 6 cm en segmento superior del lóbulo inferior derecho con centro hipodenso. Compromete el reborde pleural, sin plano de clivaje con cuerpo vertebral de T6 y arco costal adyacentes. No determina reacción perióstica agresiva. Numerosos nódulos pulmonares de distintos tamaños, los mayores de hasta 15 mm de diámetro, con centro hipodenso que compromete los distintos segmentos pulmonares bilaterales. Tráquea y bronquios principal permeables. Algunas bronquiectasias en segmento superior del lóbulo inferior derecho, a nivel de masa previamente descrita. Pequeños tapones mucosos en vía aérea distal. No se identifican áreas de condensación. No se observa derrame pleural. Corazón de tamaño normal. Calcificaciones en arterias coronarias moderada. Ateromatosis parcialmente calcificada tronco vasculares supraaórticos, que no determina estenosis significativas. No se identifican adenopatías en mediastino categóricas. Linfonodos retrocrural y periaórtico de 5 mm, así como paratraqueal derechas de 8 mm. Fracturas consolidadas en arcos costales izquierdos. Ausencia del cuerpo y manubrio esternal. Fractura con acuñamiento anterior y colapso de cuerpos vertebrales de T5 y T7. Leve acuñamiento del cuerpo vertebral de T10.

Impresión:
Masa y múltiples nódulos pulmonares bilaterales, no visibles en estudio previo de aspecto neoplásico. Moderado enfisema pulmonar bilateral. Ateromatosis aortocoronaria y de tronco vasculares supraaórticos. Fractura con acuñamiento anterior y perdida de altura de cuerpos vertebrales de T5, T7 y T10, probablemente por fenómenos de insuficiencia. Fracturas consolidadas en arcos costales izquierdos.